Informe de TC de tórax

Antecedentes clínicos:
Obs tromboembolismo pulmonar.

Hallazgos:
Adecuado contraste de la arteria pulmonar y sus ramas. No se identifica defectos de llene sugerentes de trombos. Tronco de la arteria pulmonar de 31 mm. Corazón aumentado de tamaño, por crecimiento de las cámaras izquierdas. No se observa derrame pericárdico. Calcificaciones en arterias coronarias. Aorta torácica de calibre normal, con calcificaciones parietales. Linfonodos prevasculares, paratraqueales superiores e inferiores derechos, subaórticos e hiliares derechos aumentados de tamaño hasta 13 mm. Leve derrame pleural bilateral, mayor a derecha. Vía aérea principal permeable. Engrosamiento septal y del intersticio axial liso bilateral, asociado a algunas opacidades en vidrio esmerilado perihiliares. No se observa focos de condensación ni nódulos de carácter sospechoso. Esqueleto torácico sin lesiones infiltrativas. Líquido libre peritoneal laminar perihepático.

Impresión diagnóstica:
Sin evidencias de tromboembolismo pulmonar. Signos de edema pulmonar. Leve derrame pleural bilateral, mayor a derecha. Leve dilatación de la arteria pulmonar. Dilatación de cámaras cardíacas izquierdas. Adenopatías mediastínicas e hiliares derechas. Ateromatosis aortocoronaria.